TC de tórax

Hallazgos:
Árbol traqueo-bronquial principal permeable. Traqueocele multitabicado y con contenido aéreo hacia el aspecto posterolateral de la tráquea a nivel del inlet torácico superior, de hasta 20 mm en su eje mayor, sin signos de complicación. No se observan focos de condensación ni nódulos de carácter sospechoso. Atelectasias subsegmentarias en la língula, lóbulo medio y lóbulo inferior izquierdo. No se identifica derrame pleural ni neumotórax. Corazón de tamaño normal. Grandes vasos mediastínicos de calibre y trayecto normales. Placas de ateromas complejas en el arco aórtico y aorta descendente, de superficie irregular en ésta última, y calcificaciones parietales en el origen de los vasos supraaórticos. Nódulo mediastínico anterior adyacente a la aorta ascendente de 13 mm, de contornos bien delimitados. No se observan linfonodos se mediastínicas mayores de 10 mm. Esqueleto torácico sin lesiones traumáticas ni infiltrativas evidentes. Nódulo tiroideo hipodenso en el lóbulo derecho. Calcificaciones mamarias bilaterales.

Impresión diagnóstica:
Ateromatosis aórtica. Pequeño nódulo mediastínico que puede corresponder a una adenopatía o una lesión de otra naturaleza. Se sugiere controlar.